Informe de TC de tórax

Hallazgos:
Examen técnicamente adecuado, con buena opacificación de la arteria pulmonar y sus ramas. No se observan defectos de llene en el árbol arterial pulmonar compatibles con trombos. Tronco de la arteria pulmonar de 19 mm de diámetro. Cámaras cardiacas de tamaño conservado, con relación VD/VI < 1. Como variante anatómica se observa una arteria subclavia derecha que nace directamente del cayado aórtico y cruza la línea media a nivel de T1-T3, por delante de los cuerpos vertebrales. Arteria carótida común nace directamente del cayado aórtico. No se observan linfonodos mediastínicos aumentados de tamaño. Superficies pleurales y pericardio sin alteraciones. Árbol traqueo-bronquial principal permeable. Pulmones adecuadamente insuflados, sin imágenes de condensación. Se observa al menos cinco nódulos pulmonares, el mayor mide 6 mm, en el segmento basal medial del lóbulo inferior derecho (imagen 222). Se ha hecho evidente el aumento de tamaño de un nódulo en la base izquierda, que corresponde a una lesión puntiforme en estudios previos y actualmente mide 4 mm (imagen 226) Esqueleto torácico sin lesiones significativas.

Impresión diagnóstica:
Examen sin evidencias de tromboembolismo pulmonar. Nódulos pulmonares la mayoría de ellos estables, excepto uno en la base izquierda que ha aumentado de tamaño.